TC de tórax

Descripción de hallazgos:
Árbol tráqueo-bronquial principal permeable. Grandes vasos mediastínicos de trayecto y calibre normal. Escasas placas calcificadas en las paredes aorticas. Dos nodulos de aproximadamente 3 mm de diámetro en el lobulo medio, sin cambios con respecto a examen previo. Nodulo calcificado de aspecto benigno en el segmento anterior del lobulo superior izquierdo de 3 mm de diámetro, sin cambios. No se observa derrame pleural. No se observa linfonodos mediastínicos aumentados de tamaño. Corazón de tamaño normal.

Impresión:
Pequeños nodulos pulmonares de naturaleza indeterminada en el lobulo medio, sin cambios. Nodulo calcificado de aspecto benigno en el lobulo superior izquierdo.